TOMOGRAFÍA COMPUTADA DE TÓRAX
DESCRIPCIÓN DE HALLAZGOS: Árbol traqueobronquial principal permeable. Parénquima pulmonar sin imágenes de condensación. Nódulo sólido de 9 mm y de contornos mal definido en el segmento basal posterior del LII (Imagen 280). Pequeño nódulo sólido de 3 mm en el segmento medial del LM, inespecífico (Imagen 187). Superficies pleurales y pericardio sin alteraciones. Corazón de tamaño normal. Grandes vasos mediastínicos de trayecto y calibre normales. No se observan linfonodos mediastínicos ni axilares aumentados de tamaño. No se aprecia lesiones óseas traumáticas ni destructivas evidentes en el esqueleto torácico. Lesión hipodensa en lóbulo tiroideo derecho de 15 mm.
IMPRESIÓN: Nódulo pulmonar izquierdo de naturaleza indeterminada. Se sugiere controlar. Lesión tiroidea derecha, que de estimarse clínicamente puede ser mejor caracterizada con ecografía.